TC de tórax
Hallazgos: Aorta permeable, de calibre conservado, con placas de ateroma con algunas calcificaciones. La medidas de la aorta son: Segmento Medida (mm) Anillo valvular 28 Sinusal 38 Unión sinotubular 27 Ascendente 35 Arco 28 Descendente 22 Vasos supraaórticos permeables, de calibre conservado. Arteria pulmonar permeable, de calibre conservado, sin defectos de llene sugerentes de trombosis. Corazón de tamaño normal. Calcificaciones en arterias coronarias derecha e izquierda. Traquea y bronquios permeables, con escasas secreciones en la traquea. Pulmones bien insuflados, sin sombras de condensación. Enfisema paraseptal y principalmente centroacinar bilateral de predominio en lóbulos superiores. Nódulo de 2mm calcificado en segmento anterior del lóbulo superior derecho. No se observa derrame pleural. No se observa linfonodos mediastínicos aumentados de tamaño.
Impresión diagnóstica: Ateromatosis aórtica. Calificaciones en arterias coronarias. Enfisema pulmonar. Nódulo pulmonar derecho de aspecto benigno.